Informe de TC de tórax
Hallazgos: Al comparar con estudio previo de 19 de Julio han disminuido las opacidades en vidrio esmerilado visibles. Persiste el derrame pleural derecho y condensación en lóbulo inferior, sin variaciones significativas. Ha disminuido el derrame pleural izquierdo y la condensación atelectásica concomitante. Grandes vasos de configuración y calibre normal. Ateromatosis aórtica y de arterias coronarias. Corazón de tamaño normal. No se observa linfonodos mediastínicos aumentados de tamaño.
Impresión: Disminución del derrame pleural izquierdo. Regresión parcial de las opacidades parenquimatosas visibles en examen anterior. Derrame pleural derecho y condensación del lóbulo inferior de este mismo lado sin variación significativa.